Tomografía computada de tórax

Descripción de hallazgos:
Traquea y bronquios fuentes permeables, con algunas secreciones en el lumen de la traquea. Pulmones hipoinsuflados. Condensación y atelectasia de gran parte de los lóbulos inferiores. Opacidades de relleno alveolar de distribución peribroncovascular en el lóbulo superior izquierdo. Extenso derrame pleural bilateral. No se observa neumotórax. Grandes vasos mediastínicos de calibre conservado, con extensas placas de ateroma parcialmente calcificadas parietales aórticas y tronco supraaórticos. Corazón aumentado de tamaño, con crecimiento de cavidades derechas. Calcificaciones en arterias coronarias. Extenso derrame pericárdico. Linfonodos mediastínicos de tamaño normal, con algunos de ellos calcificados en la región paratraqueal derecha. Hernia hiatal por deslizamiento con parte del fondo y cuerpo gástrico en el hemitórax izquierda. Hipercifosis dorsal.

Impresión diagnóstica:
Extenso derrame pleural bilateral. Condensación y atelectasia de los lóbulos inferiores y focos de relleno alveolar en lóbulo superior izquierdo. Ateromatosis cálcica aórtica, de troncos supraaórticos y de arterias coronarias. Cardiomegalia. Hernia hiatal por deslizamiento con parte del estómago en el hemitórax izquierdo.